Tomografía computada de tórax

Hallazgos:
Árbol traqueo-bronquial principal permeable. Traquea con morfología en “vaina de sable”, lo que sugiere una EPOC. Enfisema paraseptal y centrolobulillar en los lóbulos superiores, con algunas pequeñas bulas en LSD. No se observan imágenes de condensación. Opacidades reticulares en posiciones de declive. Nódulos pulmonares sólidos: de 5 mm adosado a la pleura en el segmento anterior del LSD (Imagen 50), de 5 mm en segmento apical del LSD (Imagen 106) y de 4 mm en segmento basal anterior - lateral del LID (Imagen 151). Superficies pleurales y pericardio sin alteraciones. Corazón de tamaño normal. Grandes vasos mediastínicos de calibre y trayecto conservado. Placas de ateromas con calcificaciones de la pared aórtica. Aorta ascendente mide 38 mm, aorta descendente mide 25 mm. Tronco de arteria pulmonar mide 26 mm. No se observan linfonodos mediastínicos mayores a 10 mm. Esqueleto torácico sin lesiones destructivas evidentes.

Impresión:
Pequeños nódulos pulmonares de naturaleza indeterminada. Enfisema pulmonar leve. Ateromatosis aórtica.